TC DE TÓRAX

HALLAZGOS:
Tráquea y bronquios de calibre normal, permeables. Pequeño nódulo indeterminado no mayor de 2 mm en segmento del lóbulo superior derecho y lóbulo inferior derechos sin cambios. Linfonodo sub cisural en lóbulo inferior derecho sin variación. Nódulo en vidrio esmerilado de 5 mm en lóbulo superior izquierdo, sin cambios. No se han agregado lesiones nodulares pulmonares ni áreas de condensación. No hay evidencias de derrame pleural. Corazón de tamaño y configuración normales. Arteria pulmonar de calibre conservado. Aorta de calibre y trayecto normales. Vena cava superior permeable. Troncos vasculares supraaórticos de calibres normales. Linfonodos calcificados en mediastino. No se han agregado adenopatías mediastínicas. Linfonodo de 6 mm paraórtico sin cambios. Pared del tórax conservado. No se identifican lesiones óseas. Cambios degenerativos de la columna dorsal. Inclinación esternal que determina deformidad anterior del tórax izquierdo.

IMPRESIÓN DIAGNÓSTICA:
Control Ca de colon. Pequeños nódulos indeterminados en el pulmón derecho, estables. Nódulo subsólido persistente en lóbulo superior izquierdo, sin cambios No hay variación significativa respecto del control tomográfico previo.